Hallazgos: Árbol traqueo-bronquial principal permeable. No se observa imágenes de condensación. Nódulos de 2 mm en los segmentos apical de LSD (imagen 128) y anterior del lóbulo superior derecho (imagen 52). Nódulos de 3 mm en la língula (imagen 144) y en el segmento basal lateral del lóbulo inferior izquierdo (imagen 229). Nódulo parcialmente calcificado de 5 mm en el segmento basal lateral del LID (imagen 208). Reticulado periférico y opacidades en vidrio esmerilado de predomino basal, con aisladas bronquiolectasias por tracción. No se observa panalización. Mínimo enfisema paraseptal. Atelectasias subsegmentarias basales posteriores. Superficies pleurales y pericardio sin alteraciones. Corazón de tamaño normal. Grandes vasos mediastínicos de trayecto normal. Leve dilatación de la aorta ascendente hasta 40 mm. Ateromatosis cálcica en el arco aórtico. No se observa linfonodos mediastínicos aumentados de tamaño. Pequeño linfonodos hiliares bilaterales de hasta 9 mm. Esqueleto torácico sin lesiones infiltrativas evidentes.
Impresión: Nódulos pulmonares de naturaleza indeterminada. Signos de enfermedad pulmonar difusa, con escasos elementos de fibrosis. Dilatación de aorta ascendente. Ateromatosis aortica.